TC DE TÓRAX

DESCRIPCIÓN DE HALLAZGOS:
Prótesis esofágica desde esófago proximal hasta esófago distal, con su extremo distal aproximadamente a 5 cm del cardias. A la altura del arco aórtico se observa una masa de partes blandas con centro necrótico, que engloba parcialmente la prótesis esofágica por delante e infiltra la pared posterior de la traquea y bronquios principales, extendiendose hacia ambos hilios. Esta masa mide aproximadamente 4 cm de diámetro transverso y provoca importante disminución de calibre de la via aérea comprometida. Las estructuras vasculares mediastínicas no presentan alteraciones salvo abundantes placas ateromatosas calcificadas en sus paredes así como en los vasos supraaórticos. Se observa algunos linfonodos paratraqueales superiores , el mayor de aproximadamente 2 cm de diámetro. Cámaras cardíacas de tamaño normal. Calcificaciones parietales aórticas. Se observa varios nódulos pulmonares (al menos 9), el mayor de ellos de aproximadamente 6 mm de diámetro en el segmento apicoposterior del lóbulo superior izquierdo. En el segmento anterior del lóbulo superior izquierdo se observa un nódulo completamente calcificado de similar tamaño.